HALLAZGOS:
Se identifican numerosos nódulos pulmonares bilaterales de distintos tamaños, algunos bien definidos y otros de contornos irregulares. El de mayor tamaño se ubica en el segmento lingular inferior y mide aproximadamente 2.2 cm. de diámetro. Adenopatía hiliar izquierda de aproximadamente 10 mm. de diámetro. Linfonodos mediastínicos para-traqueales y uno pre-vascular, menores de 10 mm. en el eje menor. Las estructuras vasculares mediastínicas no presentan alteraciones salvo algunas placas ateromatosas en las paredes aórticas calcificadas. Cámaras cardíacas de tamaño dentro de rangos normales. Nódulo hipodenso de 12 mm. de diámetro en el lóbulo tiroídeo derecho.

IMPRESIÓN:
Nódulos pulmonares bilaterales que posiblemente corresponden a metástasis. Nodulo tiroideo derecho